Descripción de hallazgos: Examen limitado por artefacto de movimiento. Adecuado contraste de arteria pulmonar y ramas segmentarias. No se observan defectos de llene sugerentes de trombos. Arteria pulmonar de calibre normal, mide 22 mm. Cámaras cardiacas de tamaño normal, con relación VD/VI menor a 1. Árbol tráqueo-bronquial principal permeable. Grandes vasos mediastínicos de trayecto y calibre normales. Opacidades en vidrio esmerilado difusas bilaterales, con compromiso casi completo del hemicampo pulmonar izquierdo y parcial del hemicampo derecho, predominando en éste en los segmentos anteriores. Nódulos de 5 mm subpleural en el segmento basal anterior derecho y de 4 mm en segmento medial del lóbulo medio. Derrame pleural laminar izquierdo. Linfonodos prevasculares y paratraqueales izquierdos de hasta 12 mm. Imagen focal hepática hiperdensa de 4 mm en segmento II.
Impresión: Examen negativo para tromboembolismo pulmonar. Opacidades en vidrio esmerilado bilaterales según lo descrito. Considerar entre los diagnósticos diferenciales infección por P. jiroveci. Adenopatías mediastínicas. Derrame pleural laminar izquierdo.